TC DE TÓRAX

DESCRIPCIÓN DE HALLAZGOS:
Examen limitado por artefacto de movimiento respiratorio. Adecuado contraste de arteria pulmonar y ramas principales. No se observa defectos de llene sugerente de trombos. Tronco de la arteria pulmonar de calibre normal. Corazón de tamaño conservado, con relación VD-VI menor a 1. Leve cantidad de líquido pericárdico. Aorta torácica de calibre normal, con placas de ateroma parietales calcificadas. Linfonodos mediastínicos de tamaño normal. Marcado ascenso del hemidiafragma derecho. Vía aérea principal permeable. Condensación y atelectasia de parte del lóbulo medio y lóbulos inferiores. Opacidades en vidrio esmerilado pulmonares bilaterales, de predominio central, mayores en el lóbulo superior derecho. Pequeño nódulo pulmonar de 3 mm en el segmento superior del lóbulo inferior derecho. Imágenes quísticas periféricas pulmonares en los lóbulos inferiores. Discreto engrosamiento septal apical bilateral. Derrame pleural bilateral leve. No se observa neumotórax. Pequeños nódulos tiroideos hipodensos. Aumento de la densidad del tejido adiposo subcutáneo de la pared torácica, compatible con edema. Catéter yugular derecho con extremo en vena cava superior.

IMPRESIÓN:
Examen sin evidencias de tromboembolismo pulmonar. Condensación y atelectasia parcial del lóbulo medio y lóbulos inferiores. Signos de edema intersticial pulmonar. Leve derrame pleural bilateral. Ateromatosis cálcica aórtica.